Tomografía computada de tórax

Hallazgos:
Examen técnicamente adecuado, con buena opacificación de la arteria pulmonar y sus ramas. No se observan defectos de llene en el árbol arterial pulmonar compatibles con trombos. Tronco de la arteria pulmonar mide 23 mm de diámetro. Corazón de tamaño normal, con relación VD/VI < 1. Grandes vasos mediastínicos de calibre y trayecto normales. Escasa placas ateromatosas calcificadas en arco aórtico. No se observa adenopatías mediastínicas. Superficie pleurales y pericardio sin alteraciones. Árbol traqueo-bronquial principal permeable, con algunas secreciones traqueales. Pulmones sin condensaciones, ni nódulos mayores a 4 mm. Esqueleto torácico sin lesiones.

Impresión:
Examen sin signos de tromboembolismo pulmonar. Leve ateromatosis aortíca.